Tomografía computada de tórax
Hallazgos: Árbol traqueo -bronquial principal permeable. Pulmones sin imágenes de condensación. Persiste sin cambios significativos, la alteración difusa de la arquitectura pulmonar caracterizado por áreas de retículo y opacidades en vidrio esmerilado de distribución peribroncovascular y periférica, con predominio basal, asociado a algunas bronquiectasias por tracción, sin panalización. Moderado derrame pleural, mayor a derecha. Corazón aumentado de tamaño. Calcificación de la válvula mitral. Leve derrame pericárdico. Grandes vasos mediastínicos de trayecto normal. Arteria pulmonar dilatada, mide 31 mm. No se observan linfonodos mediastínicos aumentados de tamaño. Alambres de esternotomía continuos. Esqueleto torácico sin lesiones óseas traumáticas ni infiltrativas.
Impresión diagnóstica: Enfermedad pulmonar difusa con elementos de de fibrosis, y patrón no consistente con UIP, estable. Cardiomegalia. Signos de hipertensión pulmonar. Moderado derrame pleural bilateral, mayor a derecha. Leve derrame pericárdico.